TC de tórax

Descripción de hallazgos:
Aorta torácica permeable, sin imágenes parietales espontáneamente hiperdensas ni flap de disección. Raíz aortica de calibre normal. Dilatación de la porción tubular proximal de la aorta ascendente, con un diámetro máximo de 50 mm en la porción tubular, con pequeños pseudoaneurismas de re-entrada .Reemplazo protésico de aorta ascendente distal. Origen de los troncos supraaórticos, tronco celíaco, arteria mesentérica superior y arterias renales permeables y de calibre conservado. Tronco de la arteria pulmonar de calibre normal. Aumento de diámetro del ventrículo izquierdo y de ambas aurículas. No se observa derrame pericárdico. Linfonodos pre-vasculares, paratraqueales inferiores derechos y cervicales izquierdos levemente aumentados de tamaño. Vía aérea principal permeable. No se observa focos de condensación. Esternotomía media dehiscente.

Impresión diagnóstica:
Cambios de aspecto postquirúrgico y dilatación de la aorta ascendente. Dilatación del ventrículo izquierdo y de las aurículas. Linfonodos mediastínicos levemente aumentados de tamaño.